HALLAZGOS: Traquea y bronquios principales permeables y de calibre conservado. No se observan nódulos pulmonares ni focos de condensación. Bandas atelectásicas subpleurales basales posteriores. Aorta de configuración y calibre normal. La aorta ascendente mide 3 cm. y la descendentes 2,4 medido a nivel de la bifurcación de la arteria pulmonar. Ateromatosis aórtica con calcificaciones que comprometen hasta la región de los senos de Valsalva. Corazón de tamaño normal. No se observa linfonodos hiliares o mediastínicos aumentados de tamaño. No observo derrame pericárdico. Pequeña hernia hiatal por deslizamiento.
IMPRESIÓN: Ateromatosis aórtica y de arterias coronarias. Hernia hiatal.